Tomografía computada de tórax
Hallazgos: Árbol traqueo bronquial principal permeable. No se observan focos de condensación ni nódulos de aspecto sospechoso. Cámaras cardiacas de tamaño normal. Grandes vasos mediastinios de calibre normal, permeables. No se observa linfonodos mediastínicos aumentados de tamaño. No se identifica derrame pleural ni pericárdico. Esqueleto óseo sin alteraciones relevantes.
Impresión: Examen sin evidencias de diseminación tumoral pulmonar.